TC de tórax

Hallazgos:
Examen limitado por artefacto de movimiento respiratorio e hipoinsuflación pulmonar. Tráquea y bronquios principales permeables. Abundantes opacidades en banda que predomina en lóbulos inferiores, sugerentes de áreas hipoventiladas. No observo foco de condensación propiamente tal. No se observa adenopatías mediastínicas. Aorta y arteria pulmonar de calibre normal. Corazón de tamaño normal. Pericardio fino, sin derrame. Tiroides aumentada de tamaño, con imagen hipodensa en su lóbulo derecho.

Impresión diagnóstica:
Abundantes atelectasias pasivas en lóbulos inferiores por hipoventilación. Aspecto de nódulo tiroideo derecho. Se sugiere estudio dirigido con ultrasonido.